Informe de TC de tórax
Antecedentes clínicos: Neoplasia colorrectal. Control. Se compara con tomografías previas, la última de noviembre de 2019.
Descripción de hallazgos: No han aparecido focos de condensación o nódulos sospechosos. Pequeños granulomas calcificados. Han aumentado de densidad las opacidades pulmonares periféricas descritas previamente y que ceden parcialmente con el paciente en prono. Enfisema pulmonar sin variaciones. Pleura normal. Aorta y arteria pulmonar de calibre conservado. Vía venosa con extremo en aurícula derecha. Corazón de tamaño normal. Linfonodos mediastínicos e hiliares de tamaño normal. Estructura ósea sin lesiones destructivas o infiltrativas.
Impresión diagnóstica: Examen sin evidencia de diseminación torácica. Aumento de compromiso pulmonar intersticial, que puede en contexto de toxicidad a tratamiento.